INFORME DE TC DE TÓRAX

HALLAZGOS:
Árbol tráqueo-bronquial principal permeable. Atelectasias subsegmentarias en los segmentos basales del lóbulo inferior izquierdo y la língula. No se observa nódulos pulmonares de aspecto sospechoso. Leve derrame pleural izquierdo asociado a discreto engrosamiento pleural liso basal. Corazón de tamaño normal. Pericardio fino, sin derrame. Grandes vasos mediastínicos de trayecto y calibre conservados. No se observa linfonodos mediastínicos aumentados de tamaño. Adenopatías axilares y retropectorales bilaterales de hasta 15 mm. Esqueleto torácico sin alteraciones traumáticas ni infiltrativas. Imágenes nodulares tiroideos bilaterales hipodensos, la mayor de 8 mm en el lóbulo tiroideo derecho.

IMPRESIÓN:
Leve derrame pleural izquierdo. Adenopatías axilares y retropectorales bilaterales. Pequeños nódulos tiroideos.